Tomografía computada de tórax
Hallazgos: Tráquea y bronquios permeables, de calibre normal. Numerosos nódulos pulmonares bilaterales distribuidos al azar, más evidentes en las regiones medias y superiores de ambos pulmones, algunos de ellos cavitados, particularmente en el lóbulo medio. Aumento de densidad en vidrio esmerilado en ambos pulmones mayores en el lóbulo inferior izquierdo con un patrón reticular intralobulillar asociado a algunos focos de relleno alveolar en la base del pulmón derecho. Leve derrame pleural bilateral. Grandes vasos de calibre y trayecto normal. Ateroesclerosis aórtica y arterias coronarias. Corazón con prominencia del ventrículo izquierdo. Pericardio sin alteraciones. Linfonodos mediastínicos levemente aumentados de tamaño. Lesiones óseas escleróticas compatible con implantes secundarios.
Impresión: Patrón micronodular bilateral asociado a focos de condensación y opacidad en vidrio esmerilado, compatible con diseminación linfohematógena. Leve derrame pleural bilateral. Ateroesclerosis aórtica y coronaria.